Tomografía computada de tórax

Hallazgos:
Nódulo tiroideo izquierdo calcificado, de centro hipodenso de 3,5 cm. desvía levemente a la traquea. Árbol tráqueo-bronquial principal permeable. Grandes vasos mediastínicos de trayecto y calibre normal, con placas calcicas parietales en tronco Braquio cefálico y Aorta. Pulmones bien insuflados, sin imágenes de condensación. Nódulo calcificado de 4 mm. en el segmento apico posterior del lóbulo superior del pulmón izquierdo. No se observa derrame pleural. Derrame pericardico laminar. No se observa linfonodos mediastínicos aumentados de tamaño. Corazón de tamaño normal.

Impresión diagnóstica:
Nódulo calcificado pulmonar izquierdo. Nódulo calcificado tiroideo izquierdo.